TOMOGRAFÍA COMPUTADA DE TÓRAX

HALLAZGOS:
Examen técnicamente adecuado, con buena opacificación de la arteria pulmonar y sus ramas. No se observan defectos de llene en el árbol arterial pulmonar compatibles con trombos. Tronco de la arteria pulmonar de 30 mm de diámetro. Corazón de tamaño conservado, con relación VD/VI < 1. Prótesis valvular mitral. No se observa derrame pericárdico. Vasos mediastínicos de calibre conservado. Ateromatosis cálcica aórtica y de vasos supraaórticos. No se observan linfonodos mediastínicos aumentados de tamaño. Leve derrame pleural izquierdo. Árbol traqueo-bronquial principal permeable. No se observan imágenes de condensación. Mínimo enfisema centrolobulillar apical. Discreto engrosamiento del intersticio axial y periférico hacia las bases. Atelectasias subsegmentarias bibasales mayores a izquierda. Alambre de esternotomía inferior fracturado.

IMPRESIÓN:
Examen sin evidencia de tromboembolismo pulmonar. Algunos signos de edema intersticial pulmonar leve. Leve derrame pleural izquierdo. Mínimo enfisema pulmonar apical. Ateromatosis aórtica y de vasos supraaórticos.